INFORME DE TC DE TÓRAX

DESCRIPCIÓN DE HALLAZGOS:
Los pequeños nódulos pulmonares descritos en exámenes previos no presentan variaciones. No han aparecido otros nódulos. No hay focos de condensación ni signos de compromiso intersticial. Grandes vasos de configuración y calibre normal. Ateromatosis aórtica. Corazón de tamaño normal.

IMPRESIÓN:
Pequeños nódulos pulmonares estables al comparar con estudios previos.